TC de tórax
Descripción de hallazgos: Adecuado contraste de la rama pulmonar y las ramas lobares, contraste subóptimo de la rama distales, en estas condiciones no se observa defectos de llenado que sugieran trombos. Corazón de tamaño normal, no se observa derrame pericárdico. Tampoco derrame pleural. Pequeña hernia hiatal por deslizamiento. Linfonodos mediastínicos de hasta 10 mm. Vía aérea principal permeable. Extensos focos de condensación que comprometen todos los lóbulos pulmonares, de distribución periférica y mayores en las bases, algunos son de distribución perilobulillar y el vidrio esmerilado es muy escaso. Sin lesiones óseas de carácter agresivo. Pequeñas secuelas de fracturas costales anteriores a izquierda.
Impresión diagnóstica: Sin evidencias de tromboembolismo pulmonar. Neumonía multifocal con patrón compatible con Covid 19, por sus características considerar evolución a neumonía en organización. Pequeña hernia hiatal.